Descripción de hallazgos:
Árbol traqueo-bronquial principal permeable. Pulmones adecuadamente insuflados, sin nódulos sospechosos. Focos parcheados de opacidades en vidrio esmerilado bilaterales de distribución peribroncovascular y periférica, de predominio en segmentos posteriores y basales, algunos tenuemente condensantes, sin signos de organización. Superficies pleurales y pericardio sin alteraciones. Corazón de tamaño normal. Grandes vasos mediastínicos de trayecto y calibre normales. No se observan linfonodos mediastínicos ni axilares aumentados de tamaño. Esqueleto torácico sin lesiones infiltrativas ni traumáticas. Lesión redondeada de aspecto quístico de 32 mm en el segmento hepático IVa.

Impresión:
Hallazgos tomográficos altamente sugerentes de neumonía por COVID-19. Lesión hepática de aspecto quístico.